TC de tórax

Hallazgos:
Árbol tráqueo-bronquial principal permeable. Grandes vasos mediastínicos de trayecto y calibre normal. Enfisema centrolobulillar y paraseptal, que predomina en los lobulos superiores. Se identifican algunas bulas apicales derechas. La masa del segmento posterior del lobulo superior derecho ha aumentado de tamaño, mide 3,3 x 2,8 cm (media 3x2 cm). Disminución del aumento de grosor de la pared posterior del bronquio lobar superior derecho y fuente derecho. Nódulo calcificado de 6 mm, en el segmento superior del lobulo inferior derecho. Nódulo calcificado de 2 mm en el segmento anterior del lobulo superior izquierdo. No se observa derrame pleural. Linfonodo subcarinal y paratraqueales superiores e inferiores bilaterales, menores de 10 mm en el eje menor. Corazón de tamaño normal. Ateromatosis calcica de la aorta Barras de fijación con tornillos transpediculares en columna dorsolumbar. No se observa nódulos en las glándulas SSRR.- Catéter de quimioterapia con su extremo distal en vena cava superior.

Impresión:
Aumento de tamaño de la masa pulmonar del lobulo superior derecho. Nódulos pulmonares calcificados, de aspecto benigno. Enfisema pulmonar. Ateromatosis calcica de la aorta